Antecedentes clínicos:
Enfisema pulmonar. Enfermedad intersticial. Nódulo en el lóbulo superior derecho. Control. Se cuenta con tomografía de noviembre de 2015 para comparar.

Descripción de hallazgos:
Tráquea y bronquios permeables. Enfisema pulmonar sin cambios significativos. Persiste una pequeña opacidad focal en el lóbulo superior derecho (imagen 95), sin cambios al comparar con estudio anterior. Persisten las opacidades en vidrio esmerilado en las regiones posteriores, patrón reticular y alguna bronquiectasias por tracción, también sin variaciones. No se observa derrame pleural. Aorta torácica y arteria pulmonar de calibre conservado. No se observan adenopatías hiliares o mediastínicas. Estructura ósea sin lesiones destructivas o infiltrativas.

Impresión diagnóstica:
Opacidad focal del lóbulo superior derecho sin variaciones. Enfisema pulmonar y enfermedad pulmonar intersticial relacionada a tabaco, sin cambios significativos.